Hallazgos: Examen técnicamente adecuado, con buena opacificación de la arteria pulmonar y sus ramas. Se identifican defectos de llene centrales con leve dilatación arterial, de ramas segmentarias para el segmento basal posterior y subsegmentarias para el segmento basal medial del lóbulo inferior derecho. Tronco de la arteria pulmonar mide 30 mm de diámetro. Cámaras cardíacas con prominencia del VD, la relación VD/VI mayor a 1. Grandes vasos mediastínicos de calibre conservado Ateromatosis coronaria, aórtica y de vasos supraaórticos. Cambios postquirúrgicos de lobectomía superior derecha. Bronquiectasias en el lóbulo medio e impactación mucosa. Han disminuido de densidad y tamaño las imágenes de condensación y relleno alveolar descritas en lóbulo medio. Persiste sin cambios significativos masa hiliar derecha descrita en estudio previo. Stent traqueal y de bronquios principales permeable. Han aumentado en número y densidad las múltiples opacidades nodulares sólidas y en vidrio esmerilado bilaterales, de predominio en campo pulmonar derecho, los cuales se asocian a engrosamiento irregular septal. Particularmente han aparecido en mayor cantidad en el lóbulo inferior izquierdo. Leve derrame pleural derecho. No se identifica derrame pleural izquierdo. Mínima cantidad de líquido pericárdico, sin cambios. Adenopatías mediastínicas, hiliares y en cadena mamaria interna derecha sin cambios. Esqueleto torácico sin lesiones óseas de aspecto agresivo. Nódulos tiroideos hipodensos sin cambios.
Impresión diagnóstica: Tromboembolismo pulmonar agudo según lo descrito, con signos de sobrecarga ventricular derecha. Disminución de la condensación del lóbulo medio. Aumento del compromiso inflamatorio-infeccioso peribronquial y de la vía aérea distal. Resto del estudio sin cambios significativos que consignar.